Tomografía computada de tórax

Hallazgos de síndrome venolobar congénito conocido. Árbol traqueo-bronquial principal permeable. Banda cicatricial post lobectomía superior izquierda, sin cambios. Las aéreas de vidrio esmerilado vistas en examen previo en la región superior izquierda se han resuelto. Enfisema pulmonar de predominio centrolobulillar sin cambios. No se identifican imágenes de condensación ni nódulos sospechosos. Placas pleurales calcificadas en la pleura mediastínica del lóbulo superior izquierdo. Pericardio sin alteraciones. Corazón en dextro-posición, sin cambios. Grandes vasos mediastínicos de trayecto y calibre normales, la arteria pulmonar de 26 mm de diámetro. Placas ateromatosis calcificadas en aorta y arteria subclavia izquierda. No se observan linfonodos mediastínicos aumentados de tamaño. Espondilosis dorsal.

Impresión:
Examen sin hallazgos sugerentes de recidiva o diseminación torácica. Resolución de las opacidades inflamatorias superiores izquierdas. Resto del estudio sin variaciones.